TC de tórax
Hallazgos: Árbol tráqueo-bronquial principal permeable. Grandes vasos mediastínicos de trayecto y calibre normal. Pulmones bien insuflados, sin imágenes de condensación. Dos nódulos pericisurales, ubicados en el segmento basal anterior del LID y en el segmento superior del LII, miden 4 mm, probablemente correspondan a linfonodos. Micronódulo ubicado en el segmento basal posterior del LLI, mide 2 mm. No se observa derrame pleural. No se observa linfonodos mediastínicos aumentados de tamaño. Corazón de tamaño normal.
Impresión diagnóstica: Nódulos pulmonares bilaterales, estables.